HALLAZGOS: Árbol tráqueo-bronquial principal permeable. Múltiples focos de condensación con signo del halo invertido asociados a leve dilatación bronquial, los mayores en el segmento lateral del lóbulo medio y segmento posterior del lóbulo inferior izquierdo. También hay infiltrado peribroncovascular del lóbulo inferior derecho, con engrosamiento y dilatación bronquial asociada. Leve patrón en mosaico con vidrio esmerilado que compromete todo el lóbulo inferior derecho y parte del segmento posterior del lóbulo superior derecho asociado a leve engrosamiento septal. Contactando con la cisura menor se observa un nódulo sólido de 8 mm de diámetro, visto en examen previo, sin cambios. Grandes vasos mediastínicos de trayecto y calibre normal. No se observa derrame pleural. Dos adenopatias paratraqueales inferiores bilaterales que miden 11 mm en su diámetro menor. Corazón de tamaño normal. Esqueleto torácico sin evidencias de lesiones óseas traumáticas ni destructivas.
IMPRESIÓN DIAGNÓSTICA: Condensaciones bilaterales según lo descrito, considerar neumonia organizada. Parece menos probable adenocarcinoma multifocal. Se sugiere controlar. Adenopatías paratraqueles bilaterales. Nódulo pulmonar sólido derecho sin cambios.